TC de tórax
Descripción de hallazgos: Tráquea y bronquios de calibre normal, permeables. Algunas bronquiectasias cilíndricas en las bases pulmonares. Enfisema centrolobulillar confluente y paraseptal sustancial con bulas de hasta 55 mm, que predomina en lóbulos superiores e impresiona estable. Retículo subpleural basal izquierdo, con algunas bronquiolectasias por tracción, estable. Área focal periférica de quistes, enfisema y bronquiolectasias por tracción en el lóbulo inferior derecho, sin cambios significativos. El vidrio esmerilado asociado en esta región ha aumentado, especialmente en el segmento basal posterior y se ha agregado un área de condensación mal delimitada periférica que compromete principalmente el segmento superior de dicho lóbulo. No se han agregado nódulos pulmonares de morfología sospechosa. No se observa derrame pleural ni pericárdico. Corazón de tamaño normal. Calcificaciones en vasos coronarios. Tronco de la arteria pulmonar de calibre normal. Aorta torácica de calibre normal, con pequeñas placas de ateroma calcificadas en el cayado. Vena cava superior de menor calibre, sin cambios significativos. No se observa linfonodos mediastínicos aumentados de tamaño. Esqueleto torácico sin lesiones de aspecto infiltrativo evidentes. Nódulo suprarrenal de 15 mm izquierdo con densidad de 4 UH, compatible con adenoma, sin variación.
Impresión diagnóstica: Aumento del vidrio esmerilado y aparición de área de condensación en el lóbulo inferior derecho, que pudieran ser de origen neoplásico. Enfisema extenso con áreas de fibrosis pulmonar, estable. Ateromatosis aortocoronaria.